Informe de TC de tórax

Hallazgos:
Nódulo pulmonar en segmento apical del LSD permanence sin cambios respecto a estudio previo. No se observan nuevos nódulos pulmonares. Enfisema pulmonar centrolobulillar. Árbol tráqueo-bronquial principal permeable. Grandes vasos mediastínicos de trayecto y calibre normal. Pulmones bien insuflados, sin imágenes de condensación. No se observa derrame pleural. No se observa linfonodos mediastínicos aumentados de tamaño. Corazón de tamaño normal. Se observa engrosamiento pericárdico focal anterior.

Impresión:
Control de nódulo pulmonar en lóbulo superior derecho sin cambios respecto a estudio previo. Leve enfisema pulmonar.